Informe de TC de tórax

Hallazgos:
En relación base del cuello se observa una colección liquida, espontáneamente hiperdensa, que desplaza a la vena yugular y arteria carótida común derecha y se extiende hacia el mediastino superior, infiltrando el tejido adiposo paratraqueal derecho, compatible con un hematoma. A nivel paratraqueal mide 3 cms de eje transverso. Los controles radiográficos previos muestran disminución del hematoma mediastínico. Árbol tráqueo-bronquial principal permeable.. Catéter venoso central que ingresa por vena subclavia izquierda, con extremo distal en vena cava superior. Grandes vasos mediastínicos de calibre normal, permeables. Extensa condensación del lóbulo inferior derecho asociado a leve derrame pleural ipsilateral. Zonas de relleno alveolar a nivel de la língula. No se observa linfonodos mediastínicos aumentados de tamaño. Corazón de tamaño normal, no se observa derrame pericárdico.

Impresión:
Neumonia del lóbulo inferior derecho y língula izquierda, asociado a leve derrame pleural derecho. Hematoma de base cuello y mediastino superior, sin evidencias de sangrado activo.